Tomografía computada de tórax

Hallazgos:
Árbol tráqueo-bronquial principal permeable. Grandes vasos mediastínicos de trayecto y calibre normal. Pulmones bien insuflados. Opacidades en vidrio esmerilado de distribución parcheada bilaterales asociado a densidades centrolobulillares algunas con morfología en árbol en brote. Focos de condensación con broncograma aéreo asociado a atelectasia en ambos lóbulos inferiores. Leve derrame pleural bilateral. No se observa linfonodos mediastínicos aumentados de tamaño. Corazón de tamaño normal.

Impresión diagnóstica:
Enfermedad pulmonar multifocal. La presencia de imágenes en “arbol en brote” sugiere naturaleza infecciosa. .